Informe de TC de tórax
Hallazgos: Árbol tráqueo-bronquial principal permeable. Grandes vasos mediastínicos de trayecto y calibre normal. Calcificaciones parietales en el arco aortico. Pulmones bien insuflados, sin sombras de condensación. Pequeños nódulos menores de 4 mm en ambos pulmones, de aspecto inespecífico. No se observa derrame pleural. No se observa linfonodos mediastínicos aumentados de tamaño. Corazón de tamaño normal.
Impresión diagnóstica: Pequeños nódulos pulmonares de naturaleza indeterminada.